HALLAZGOS:
Traquea y bronquios principales permeables. El lumen del bronquio lobar inferior derecho asi como de bronquios segmentarios y subsegmentarios en ambos lóbulos inferiores, se observan ocupados por secreciones. Extensos focos parchados de condensación periféricos bilaterales periféricos y peribroncovasculares, bilaterales, mayores en los lóbulos inferiores. Se asocian a densidades centrolobulillares y areas de atenuacion en vidrio esmerilado. Dilatación y distorsión de estructuras bronquiales en el lobulo superior derecho en relacion a focos de condensacion. Patron reticular irregular periférico en lobulos superiores (no evaluable en lóbulos inferiores por presencia de condensaciones). Superficies pleurales y pericardio sin alteraciones. Corazón de tamaño normal. Calcificaciones en arterias coronarias. Grandes vasos mediastínicos de calibre normales. Escasas placas calcificadas en las paredes aorticas. Algunos linfonodos mediastinicos e hiliares discretamente aumentados de tamaño, posiblemente reactivos. Esqueleto torácico sin lesiones. Gran hernia hiatal con ascenso de la cámara gástrica con disposición organo axial.

IMPRESIÓN DIAGNÓSTICA:
Condensaciones pulmonares multifocales de predominio en lobulos inferiores, compatible con neumonia. ¿aspiración?